Hallazgos:
Se obtiene contraste adecuado de la arteria pulmonar y sus ramas. Tronco de la arteria pulmonar de calibre normal. No se observa defectos de llene sugerentes de trombo hasta ramas segmentarias. Cámaras cardiacas de tamaño normal. Relación VD/VI menor a 1. Árbol traqueo-bronquial principal permeable. Aorta de trayecto y calibre normal. Pulmones bien insuflados, sin sombras de condensación. Nódulo de 3 mm en el segmento lateral del lóbulo medio. No se observa derrame pleural. No se observa linfonodos mediastínicos aumentados de tamaño.

Impresión:
Examen sin signos de tromboembolia pulmonar. Pequeño nódulo pulmonar de naturaleza indeterminada.